TC de tórax
Hallazgos: Árbol tráqueo-bronquial principal permeable. Grandes vasos mediastínicos de trayecto y calibre normal. Placas calcificadas en las paredes aórticas. Nodulo de 3 mm en el segmento posterior del lobulo superior derecho, paracisural No se observa derrame pleural. No se observa linfonodos mediastínicos aumentados de tamaño. Corazón de tamaño normal. Calcificaciones en arterias coronarias.
Impresión diagnóstica: Pequeño nódulo de naturaleza indeterminada en el pulmón derecho. Ateromatosis calcica aortica y coronaria.